Descripción de hallazgos: Arteria pulmonar permeable y de calibre conservado al igual que ramas principales y segmentarias, sin signos de trombosis. Se observan adenopatias en mediastino anterior de 3,5 cms , en ventana aorto pulmonar y paratraqueales de hasta 12 mm Condensaciones basales bilaterales de predominio izquierdo con broncograma aereo y ani vel de la lingula No hay derrame pleural. Corazon de tamaño en limite alto. Colelitiasis
Impresión: Examen negativo para TEP Condensaciones bilaterales Adenopatias mediastínicas inespecificas. Colelitiasis